Hallazgos:
Vía aérea principal permeable, escasas secreciones en bronquio fuente izquierdo. Tubo traqueal a 61 mm de la carina. Atelectasias subsegmentarias bibasales posteriores y escasos focos de relleno alveolar basales posteriores izquierdos, significativamente menores que en examen previo. No se identifica nódulos sospechosos. Leve derrame pleural derecho y laminar izquierdo. No se observa neumotórax. Grandes vasos del mediastino permeables. Leve dilatación de la aorta ascendente hasta 40 mm. Placas de ateroma parcialmente calcificadas aórticas. Corazón de tamaño conservado. Prótesis valvular mitral. Calcificaciones coronarias y cambios de cirugía de revascularización miocárdica. Moderado derrame pericárdico, algo menor que en examen previo. No se identifica adenopatías mediastínicas. Leve cantidad de líquido en mediastino anterior y una burbuja de gas, sin identificarse colecciones. Catéter yugular derecho con extremo distal insinuado en aurícula derecha y catéter central izquierdo con extremo distal en vena cava superior. Sonda enteral avanzada a abdomen. Alambres de esternotomía continuos. Electrodos epicárdicos. No se observa lesiones óseas destructivas.

Impresión:
Significativa disminución de los focos de relleno alveolar bibasales. Leve derrame pleural derecho y laminar izquierdo. Moderado derrame pericárdico.